Tomografía computada de tórax

Hallazgos:
Árbol traqueo-bronquial principal permeable. Pequeños engrosamientos nodulares de la pared anterior de la tráquea, inespecíficos. Derrame pleural derecho severo, asociado a neumotórax moderado, sin desviación mediastínica. Esto determina atelectasia completa del lóbulo inferior derecho y parcial del lóbulo medio y lóbulo superior derecho. Pulmón izquierdo sin alteraciones. Derrame pleural laminar izquierdo. Grandes vasos del mediastino calibre conservado, con calcificaciones parietales aórticas. Corazón de tamaño normal. No se observa adenopatías mediastínicas. Signos de daño hepático crónico, con moderada ascitis y esplenomegalia. Colelitiasis. Leve acuñamiento de la plataforma superior de la vértebra L1. No se observa lesiones óseas infiltrativas.

Impresión:
Hidroneumotórax derecho severo, según lo descrito. Signos de daño hepático crónico e hipertensión portal. Colelitiasis. Ateromatosis aórtica.